TC de tórax
Antecedentes: Examen preoperatorio de cirugía de revascularización miocárdica.
Descripción de hallazgos: En el territorio vascular pulmonar no se observan defectos de llene que sugieran trombos. El tronco de la arteria pulmonar de calibre normal. Aorta torácica de trayecto y calibre conservado. Troncos supraaórticos permeables. Escasas calcificaciones en la raíz aórtica. El nacimiento de arterias coronarias es normal. En relación al trayecto de la arteria circunfleja se observa una imagen vascular dilatada de 8 mm de diámetro que impresoina corresponder a un aneurisma a este nivel, lo que puede ser corroborado con examen gatillado. Corazón de tamaño normal. No se observan adenopatías hiliares o mediastínicas. Tráquea y bronquios permeables, de calibre conservado. Parénquima pulmonar sin focos de condensación ni nódulos sospechosos. Quiste espacio aéreo aislado en el lóbulo inferior derecho. No se observa derrame pleural o neumotórax. Estructura ósea sin lesiones.